TOMOGRAFÍA COMPUTADA DE TÓRAX
DESCRIPCIÓN DE HALLAZGOS: Árbol traqueo-bronquial principal permeable. Cambios cicatriciales en el lóbulo superior izquierdo sin variaciones significativas. No han aparecido nuevos nódulos. No se evidencia cambios significativos en los nódulos en control. El nódulo en vidrio esmerilado apical derecho mide 4 mm (imagen 63) y el nódulo sólido del lóbulo superior izquierdo mide 4 mm (imagen 85). No se identifican focos de condensación. Superficies pleurales y pericardio sin alteraciones. Corazón de tamaño normal. Grandes vasos mediastínicos de trayecto y calibre normales. Reservorio de quimioterapia en la región pectoral derecha con su extremo distal en vena cava superior. No se observan linfonodos mediastínicos aumentados de tamaño. Esqueleto torácico sin lesiones traumáticas ni infiltrativas evidentes. Bocio multinodular, sin cambios significativos.
IMPRESIÓN: Examen sin hallazgos sugerentes de diseminación en el tórax. No hay cambios significativos respecto estudio previo.